TC DE TÓRAX
DESCRIPCIÓN DE HALLAZGOS: Existe una adecuada representación de la aorta torácica, demostrando raíz aórtica de morfología tricúspide y calibre normal. Aorta ascendente de 33 mm sin alteraciones parietales. Arco aórtico de calibre y configuración normal, como variante presenta origen independiente para arteria vertebral. El trayecto proximal de los tronco supra aórticos se ve permeable y sin alteraciones parietales. Aorta descendente de calibre normal, sin áreas de estenosis que sugieran coartación. No se observa colaterales arteriales intercostales ni mamarias internas. Corazón de tamaño normal. Arteria pulmonar de calibre normal, permeable. Tráquea y bronquios principales permeables de calibre normal. Pulmones de volumen y arquitectura conservados. No observo lesiones óseas destructivas del tórax.
IMPRESIÓN DIAGNÓSTICA: Angiotac de aorta torácica sin hallazgos de significado patológico.